Informe de TC de tórax
Hallazgos: árbol traqueo bronquial principal permeable Disminución de volumen de ambos lóbulos inferiores, con opacidades reticulares en los segmentos basales posteriores de ambos lóbulos inferiores, asociado a bronquiolectasias y algunas bandas atelectasicas bibasales. Grandes vasos mediastínicos de trayecto normal. Se identifica un defecto de llene central en la arteria pulmonar derecha, compatible con trombo, que compromete la rama del segmento posterior del lóbulo superior derecho y se extiende hacia la arteria interlobar, con compromiso del lóbulo medio, segmento apical, anterior , medial y lateral, del lóbulo inferior. El tronco de la arteria pulmonar mide 28 mm. Ateromatosis aórtica.Trombo en el cayado aórtico adyacente a una placa de ateroma parcialmente calcificada. Cámaras cardiacas de tamaño conservado con relación VD/VI menor a 1. Trombo en la aurícula derecha de 17 mm. Superficies pleurales y pericardio sin alteraciones. No se identifican linfonodos mediastinos aumentados de tamaño. Esqueleto torácico sin lesiones traumáticas ni infiltrativas evidentes. Cambios degenerativos a nivel de la columna dorsal.
Impresión: Tromboembolismo pulmonar agudo derecho, sin signos de sobrecarga ventricular. Trombo en la aurícula derecha. Trombo adherido a la pared en el cayado aórtico. Ateromatosis aortica.